Descripción de hallazgos:
Tráquea y bronquios principales permeables. No se observa focos de condensación. Numerosos nódulos pulmonares en vidrio esmerilado bilaterales menores de 10 mm, los cuales han disminuido en número respecto a estudio previo. Si bien la mayoría también presenta menor tamaño, se observa la aparición de escasos nuevos nódulos (ejemplo imagen 194, pericisural derecho) y otros muestran discreto mayor tamaño (imagen 124 en segmento anterior del lóbulo superior izquierdo, de 6 mm actual y antes 3 mm). Leve enfisema centroacinar, estable. Banda atelectásica en segmento basal anteromedial. Corazón de tamaño normal. No se observa derrame pleural ni pericárdico. Grandes vasos mediastínicos de calibre conservado. Ateromatosis de arterias coronarias, aorta y vasos supraaórticos. Stent en DA. No se observa linfonodos mediastínicos mayores de 10 mm. Esqueleto torácico sin lesiones destructivas evidentes. Cambios degenerativos de columna dorsal. Reservorio de quimioterapia en región pectoral derecha, con extremo distal de catéter en la unión cavoatrial. Resto del estudio sin nuevos hallazgos.

Impresión:
Persisten los numerosos nódulos pulmonares en vidrio esmerilado, de probable origen inflamatorio infeccioso, que en su mayoría han disminuido de tamaño y número al comparar con estudio previo. Enfisema pulmonar leve. Ateromatosis aortocoronaria y de vasos supraaórticos.